Tomografía computada de tórax
Hallazgos: Tubo traqueal con extremo distal a 27 mm de la carina. Vía aérea principal permeable. Enfisema paraseptal leve y trazas de centroacinar. Aparición de focos de condensación en el segmento medial del LM, posiblemente post tratamiento. Atelectasia parcial de ambos lóbulos inferiores y, en menor medida, de los lóbulos superiores. Opacidades pulmonares en el lóbulo inferior derecho, de aspecto atelectásico. Han aparecido dos nódulos en el pulmón derecho una adyacente a la cisura mayor de 15 mm y otro basal de 13 mm, posiblemente inflamatorios. Leve a moderado neumotórax derecho. Leve derrame pleural bilateral, de menor cuantía respecto a estudio previo. Grandes vasos mediastínicos permeables. Tronco de la arteria pulmonar de calibre normal, con similar dilatación de sus ramas principales. Ateromatosis aórtica. Corazón de tamaño normal. Ateromatosis de vasos coronarios. No se observa derrame pericárdico. Cambios postquirúrgicos con regresión parcial de las colecciones anfractuosas del mediastino visceral, persistiendo el aumento de atenuación del tejido adiposo circundante, extendiéndose hasta el nivel de la crura diafragmática derecha, asociado a leve neumomediastino. Instalación de dos tubos de drenaje, uno pleural derecho en el tercio superior y el otro con su extremo distal en el mediastino visceral. Enfisema de las partes blandas de la pared toracoabdominal derecha. No se observan linfonodos mediastínicos mayores de 10 mm. No se identifica lesiones óseas destructivas. Catéter central subclavio izquierdo con extremo distal en vena innominada, sin cambios. Líquido laminar perihepático. Adenopatías en el ligamento gastrohepático de aproximadamente 16 mm. Resto del estudio sin cambios.
Impresión: Control de mediastinitis descendente, con disminución de tamaño de las colecciones del mediastino visceral, persistencia de los cambios inflamatorios del tejido adiposo adyacente y leve neumomediastino. Aparición de pequeñas condensaciones de aspecto nodular a derecha. Leve a moderado neumotórax derecho. Leve derrame pleural bilateral, de menor cuantía. Moderado enfisema de pared torácica derecha. Resto del estudio sin cambios significativos.